Informe de TC de tórax
Antecedentes clínicos: Obs accidente cerebrovascular, Obs derrame pleural, neumonía.
Hallazgos: Vía aérea principal permeable. Tubo traqueal con extremo distal a 28 mm de la carina. Engrosamiento de paredes bronquiales. Moderado enfisema pulmonar de predominio centrolobulillar. Foco de condensación que compromete los segmentos apicoposterior y lingular de lóbulo superior izquierdo, asociado a signos de disminución de volumen. Pequeño foco de condensación basal posterior derecho. No se observa nódulos pulmonares sospechosos. Escasas opacidad en esmerilado periféricas en el lóbulo superior derecho. Leve derrame pleural bilateral. Grandes vasos mediastínicos de calibre conservado, con calcificaciones parietales aórticas y en troncos supraaórticos. Catéter central derecho con extremo distal en vena cava superior. Corazón de tamaño normal. Calcificaciones coronarias. No se observa derrame pericárdico. Linfonodos mediastínicos de tamaño normal. No se observa adenopatías hiliares ni axilares. Sonda enteral avanzada a estómago. Esqueleto torácico sin lesiones destructivas. Nódulo hipodenso renal izquierdo de aspecto quístico, de 39 mm.
Impresión diagnóstica: Condensación y atelectasia del lóbulo superior izquierdo. Pequeño foco de condensación basal derecho. Leve derrame pleural bilateral. Enfisema pulmonar. Ateromatosis aortocoronaria.